HALLAZGOS:
Tráquea y bronquios principales permeables, dilatados. Extensas bronquiectasias quísticas y varicosas bilaterales de predominio superior, alcanzando hasta 58 mm en el lóbulo superior derecho. Tres de estas bronquiectasias presentan nódulos intracavitarios (uno a derecha y dos a izquierda), con aspecto de micetomas, el del segmento anterior del lóbulo superior izquierdo no estaba presente en estudio previo (imagen 114). Nódulos centrolobulillares bibasales asociado a pequeños focos de relleno alveolar, presentes en estudio previo. No se observa nódulos pulmonares de morfología sospechosa. No se observa derrame pleural. Pericardio sin alteraciones. Corazón y grandes vasos mediastino de calibre conservado, con placas calcificadas aórticas y coronarias. Dilatación difusa del esófago torácico. No se identifica linfonodos mediastínicos aumentados de tamaño. No se observa lesiones óseas destructivas. Incurvación escoliótica de columna dorsolumbar de convexidad derecha.

IMPRESIÓN:
Bronquiectasias bilaterales, algunas de los lóbulos superiores con aspecto de micetomas. Focos de relleno alveolar y nódulos centrolobulillares bibasales, posiblemente de naturaleza inflamatoria. Resto del estudio sin cambios significativos.